DESCRIPCIÓN DE HALLAZGOS: Examen técnicamente adecuado, con buena opacificación de la arteria pulmonar y sus ramas. No se observan defectos de llene en el árbol arterial pulmonar compatibles con trombos. Leve dilatación del tronco de la arteria pulmonar de 30 mm de diámetro. Corazón aumentado de tamaño, con dilatación biauricular. Relación VD/VI conservada. Aumento del derrame pericárdico, actualmente moderado. Signos e reflujo hacia las venas suprahepáticas. Dilatación de la aorta ascendente de hasta 40 mm, sin variaciones. El resto de los grandes vasos mediastínicos mantiene calibre conservado. Ateromatosis calcificada aortocoronaria. No han aparecido linfonodos mediastínicos aumentados de tamaño. Vía aérea principal permeable. Han aumentado de tamaño los focos de condensación visibles en el segmento apicoposterior del LSI y segmento superior del LII, apreciándose cavitación del foco de mayor tamaño descrito en el estudio anterior. Opacidades en vidrio esmerilado bilaterales. Atelectasia parcial de segmentos basales posteriores de los lóbulos inferiores. Aumento del derrame pleural bilateral, persistiendo en cantidad moderada, mayor a izquierda. Se aprecia de mayor densidad respecto estudio previo (25 UH). Cambios edematosos del celular subcutáneo y en la raíz del mesenterio. Resto del estudio sin cambios significativos.
IMPRESIÓN: Examen sin evidencias de tromboembolismo pulmonar. Aumento de los focos de condensación y vidrio esmerilado, con cavitación del foco en segmento superior del LII. Signos de hipertensión pulmonar. Aumento del derrame pleural bilateral, mayor a izquierda.